Hallazgos:
Examen espirado y con importante artefacto por movimiento. Tráquea y bronquios fuente principales permeables. Opacidades de relleno alveolar en el lóbulo medio y otras en vidrio esmerilado del segmento posterior de lóbulo superior derecho. Atelectasia casi completa del lóbulo inferior ipsilateral, asociadas a derrame pleural con signos de organización. Pericardio sin alteraciones. Corazón de tamaño normal. Tronco la arteria pulmonar aumentado de calibre, mide hasta 32 mm de diámetro. Resto de los grandes vasos mediastínicos de trayecto y calibre normales. Ateromatosis aórtica y de troncos supraaórticos. Algunas adenopatías mediastínicas subaórticas e hiliares izquierdas de hasta 13 mm. Esqueleto torácico sin lesiones infiltrativas evidentes. Cambios degenerativos vertebrales dorsales multisegmentarios, con calcificación de ligamento longitudinal común anterior.

Impresión:
Opacidades de relleno alveolar y en vidrio esmerilado de posible etiología inflamatoria- infecciosa asociadas a atelectasias de segmentos posteriores derechos. Derrame pleural derecho con signos de organización. Aumento de calibre del tronco de la arteria pulmonar. Ateromatosis aórtica y de troncos supraaórticos. Adenopatías mediastínicas.